Tomografía computada de tórax

Descripción de hallazgos:
Adenopatias prevasculares, pretraqueales, subcarinales, paraesofágicos, de la ventana aorto-pulmonar, precardiacos e hiliares, de hasta 19mm a nivel pretraqueal. Árbol tráqueo-bronquial principal permeable. Grandes vasos mediastínicos de trayecto y calibre normal. Pulmones bien insuflados, sin sombras de condensación. Nódulo pulmonar de 4mm lingular paracisural No se observa derrame pleural ni pericardico. Corazón de tamaño normal.

Impresión:
Adenopatias mediastínicas e hiliares. Pequeno nódulo pulmonar de naturaleza indeterminada.